Descripción de hallazgos:
Aorta de trayecto calibre normales, permeable. Presenta múltiples placas ateromatosas calcificadas, incluyendo parte de troncos supraórticos. No se observan defectos de llene o flaps intimales. No se observan defectos de llene en el árbol arterial pulmonar compatibles con trombos. Tronco de la arteria pulmonar de calibre normal, mide 22mm, sin embargo se observa dilatación de sus ramas pulmonares derecha e izquierda. Cámaras cardiacas de tamaño conservado, con relación VD/VI < 1. No se observa derrame plural ni pericárdico. Árbol traqueo-bronquial principal permeable. Masa de aspecto neoplásico en el segmento posterior del LSD, de 58 x 40 x 26mm aproximadamente, de límites poco precisos, que infiltra el parénquima adyacente y que impresiona no comprometer los vasos adyacentes. Hacia lateral contacta e infiltra discretamente la pleura parietal. Engrosamiento del intersticio periférico de predominio bibasal, con algunos focos sutiles de vidrio esmerilado en la base izquierda. Fenómenos hipoventilatorios bibasales. No se observan otros nódulos. Adenopatía hiliar derecha de 14mm. Adenopatías mediastínicas de hasta 10mm, subcarinales, en ventana aortopulmonar, prevasculares y paratraqueales inferiores. Tiroides aumentada de tamaño.

Impresión:
Masa pulmonar derecha de aspecto neoplásico con infiltración pleural. Engrosamiento septal bibasal que puede estar en contexto de una linfangitis carcinomatosa. Dilatación de ramas arteriales pulmonares derecha e izquierda. Adenopatía hiliar derecha y mediastínicas. Tiroides aumentada de tamaño.